Tomografía computada de tórax
Hallazgos: La aorta torácica es de calibre normal, leve engrosamiento parietal del arco. Ambas carótidas comunes estenóticas ( app 4 mm) y de pared engrosada. Arterias vertebrales de calibre normal. Ambas arterias subclavias impresionan ocluidas en origen y con circulación colateral vía intercostales y a través de de la pared torácica hacia las arterias axilares. Árbol tráqueo-bronquial principal permeable. En ambos lóbulos superiores se observan pequeñas áreas de consolidación, distorsión de la arquitectura, nódulos calcificados y bronquiectasias que puede corresponder a lesiones cicatriciales, mas acentuado a izquierda. Dos nódulos pulmonares de 5mm en el segmento lateral del LMD. Nódulo de 3mm en el segmento apicoposterior del LSI. No se observa derrame pleural. No se observa linfonodos mediastínicos aumentados de tamaño. Corazón de tamaño normal. Elevación del hemidiafragma derecho, hepatoesplenomegalia.
Impresión diagnóstica: Oclusión y estenosis de troncos supraorticos asociados a compromiso del arco, plantea como primera posibilidad vasculitis. Opacidades apicales de aspecto cicatricial. Nódulos pulmonares indeterminados. Hepatoesplenomegalia.